DESCRIPCIÓN DE HALLAZGOS:
Árbol traqueo-bronquial principal permeable. No se observa focos de condensación ni nódulos sospechosos. Nódulo calcificado de 5 mm en lóbulo inferior izquierdo, benigno. Finas bandas atelectásicas en língula y escasas subpleurales. Superficies pleurales y pericardio sin alteraciones. Corazón de tamaño normal. Grandes vasos mediastínicos de calibre y trayecto conservados. Escasas calcificaciones parietales en aorta y en nacimiento de subclavia derecha. No observo linfonodos aumentados de tamaño. Linfonodo calcificado hiliar izquierdo. No se identifican lesiones infiltrativas en esqueleto torácico.

IMPRESIÓN DIAGNÓSTICA:
Leve ateromatosis aórtica y de vasos supraaórticos.